Informe de TC de tórax
Descripción de hallazgos: Árbol tráqueo-bronquial principal permeable. Grandes vasos mediastínicos de trayecto y calibre normal. Pulmon izquierdo bien insuflado, sin sombras de condensación ni nódulos. Pulmon derecho disminuido de volumen. Engrosamiento nodular de la pleura mediastínica, pared torácica derecha y extensión a la cisura mayor y menor, con algunas colecciones líquidas en su interior. Engrosamiento pleural calcificado posterior derecho (pleurodesis) Adenopatías mediastínicas paracardiaca derecha y paraesofágica izquierda. Placa pleural calcificada de 1,7 cm en la región posterior del tercio medio del hemitórax izquierdo. Corazón de tamaño normal. Hernia del hiato esofágico. Se observan 5 quistes hepáticos de contenido hipodenso, de aspecto simple, el mayor de ellos mide 1,5 cm de diámetro axial en el segmento VIII
Impresión: Hallazgos descritos compatibles con antecedente de mesotelioma Hernia del hiato esofágico. Quistes hepáticos de aspecto simple